TC de tórax

Hallazgos:
Vía aérea principal permeable. No se observa focos de condensación. Persisten pequeños nódulos de 3 mm en el lóbulo superior derecho segmento apical (imagen 43) y de 2 mm en el segmento ápico-posterior del lóbulo superior izquierdo (imagen 21) que no han variado respecto a examen previo. No han aparecido nuevos nódulos. Pequeña imagen de enfisema paraseptal en lóbulo superior izquierdo, sin cambios. Banda parenquimatosa en el segmento medial del lóbulo medio de aspecto residual. No se observa derrame pleural. Grandes vasos mediastínicos permeables, ateromatosis aórtica. Corazón de tamaño normal. Calcificaciones en el anillo mitral. Calcificaciones coronarias. No se observa linfonodos mediastínicos mayores a 10 mm. Linfonodo paracardiaco derecho de 4 mm, de leve menor tamaño (medía 6 mm). Reservorio subcutáneo pectoral izquierdo, con extremo distal del catéter en la aurícula derecha. Esqueleto torácico sin lesiones destructivas. Nódulos hipodensos tiroideos bilaterales, el mayor a izquierda de 6mm

Impresión:
Examen sin cambios significativos.